TC de tórax

Antecedentes:
Disnea.

Hallazgos:
Artefacto de movimiento respiratorio e hipoinsuflación que limitan la evaluación. Tráquea y bronquios principales permeables. Leve engrosamiento bronquial. Secreciones en tráquea y bronquio fuente izquierdo. Imágenes de impactación mucosa de la vía aérea distal algo mayor en lóbulo superior derecho y en ambos lóbulos inferiores. No se identifican imágenes de condensación ni nódulos sospechosos mayores de 5 mm. Opacidades atelectásicas en lóbulo medio y base pulmonar derecha. Pericardio fino, sin derrame. No se observa derrame pleural. Grandes vasos mediastínicos de calibre conservado. Calcificaciones parietales aórticas y en vasos supraaórticos. Corazón de tamaño normal. Calcificaciones coronarias. No observo adenopatías mediastínicas mayores de 10 mm. Esqueleto torácico sin lesiones infiltrativas evidentes. Cambios degenerativos en columna dorsal.

Impresión:
Signos de compromiso inflamatorio infeccioso de la vía aérea. Ateromatosis aortocoronaria.